HALLAZGOS:
Traquea y bronquios principales permeables. En el segmento apical del lóbulo superior derecho persiste un nódulo mal delimitado de 5 mm y una opacidad en vidrio esmerilado, de 4 mm, que no han variado respecto a control previo. No se observan nuevos nódulos pulmonares. No hay signos de compromiso intersticial. En el mediastino no se observan adenopatías, aorta y arteria pulmonar de calibre normales. No se demostró lesiones óseas sospechosas.

IMPRESIÓN DIAGNÓSTICA:
Nódulo del lóbulo superior derecho y pequeña opacidad en vidrio esmerilado en ese mismo segmento, que han permanecido estables al comparar con estudio previo.